Tomografía computada de tórax
Hallazgos: Traquea y bronquios permeables, de calibre conservado. Escasas imágenes de enfisema pulmonar. Persiste una opacidad en vidrio esmerilado en el lóbulo superior derecho, segmento posterior y dos nódulos subpleurales de 3 y 5 mm ubicado en el segmento apical del lóbulo superior derecho y el segmento posterior del lóbulo inferior derecho. No se observan otras imágenes nodulares. Leves cambos cicatriciales en la región paramediastínica superior izquierda. No se observa derrame pleural. Grandes vasos mediastínicos de trayecto y calibre conservado. Corazón de tamaño normal. Pericardio sin alteraciones. Linfonodos hiliares y mediastínicos de tamaño normal. Catéter de quimioterapia con extremo insinuado en la vena cava superior. Hay circulación colateral por la pared torácica, lo que sugiere algún grado de estenosis de la arteria subclavia en relación al trayecto del catéter. No se observan lesiones óseas destructivas.
Impresión: Pequeños nódulos pulmonares estables.